TC de tórax

Hallazgos:
Examen limitado por artefacto de movimiento y adquisición en espiración. Buena opacificación de la arteria pulmonar y sus ramas. No se observa defectos de llene en el árbol arterial pulmonar compatibles con trombos. Tronco de la arteria pulmonar de 25 mm de diámetro. Cámaras cardiacas de tamaño conservado, con relación VD/VI menor a 1. Restantes vasos mediastínicos sin alteraciones. Ateromatosis calcificada aortica. Como variante anatómica la arteria vertebral izquierda tiene su origen en la aorta. Adenopatías paratraqueales inferiores e hiliares derechas de hasta 11 mm, sin cambios. Superficies pleurales y pericardio sin alteraciones. Árbol traqueo-bronquial principal permeable. Paredes bronquiales engrosadas. Persisten las zonas de vidrio esmerilado peribroncovascular y en las bases, asociadas a engrosamiento de los septos interlobulillares, bronquiolectasias por tracción y zonas de retículo de predominio periférico, sin cambios significativos. Discreto aumento del engrosamiento septal en los lóbulos superiores. Esqueleto torácico sin lesiones traumáticas ni infiltrativas evidentes. Aumento de tamaño de la glándula tiroides con un nódulo hipodenso de 7 mm en el lóbulo izquierdo.

Impresión:
Examen sin evidencias de tromboembolismo pulmonar. Enfermedad pulmonar intersticial con elementos de fibrosis, sin caracteres de especificidad, estable. Algunos signos de edema pulmonar intersticial. Adenopatías mediastínicas. Bocio y nódulo tiroideo izquierdo. Ateromatosis aórtica.